Informe de TC de tórax

Hallazgos:
Artefactos por movimiento respiratorio e insuficiente opacificación de la arteria pulmonar. En estas condiciones se aprecian defectos de llene en las ramas arteriales para los segmentos basal posterior y basal lateral derechos y basal anteromedial y basal posterior izquierdos. Tronco de la arteria pulmonar de 26 mm de diámetro. Cámaras cardiacas de tamaño conservado, con relación VD/VI < 1. Grandes vasos mediastínicos de trayecto y calibre conservados. No se observan linfonodos mediastínicos aumentados de tamaño. Superficies pleurales y pericardio sin alteraciones. Árbol traquebronquial principal permeable. Vidrio esmerilado en las porciones en decúbito del parénquima pulmonar posiblemente por hipoinsuflación. Bandas atelectásicas basales bilaterales. Sin imágenes categóricas de condensación ni nódulos. Sin lesiones óseas traumáticas ni destructivas. Espondilosis dorsal media.

Impresión diagnóstica:
Tromboembolismo pulmonar agudo sin signos de sobrecarga ventricular derecha.